TC DE TÓRAX

HALLAZGOS:
Árbol tráqueo bronquial principal permeable. Nódulos pulmonares bilaterales sólidos de distribución al azar, de distintos tamaños, algunos cavitados, siendo el de mayor tamaño un nódulo peribroncovascular del segmento basal lateral del lóbulo inferior izquierdo (imagen 192), que mide aproximadamente 16 mm. Superficies pleurales y pericardio sin alteraciones. Corazón de tamaño normal. Grandes vasos mediastínicos de calibre y trayecto conservados. Fina calcificación de la aorta ascendente. No se observa linfonodos mediastínicos aumentados de tamaño. Linfonodos axilares derechos aumentados de tamaño, de 12 mm a derecha. Adenopatía hiliar derecha de 11 mm. Alteración de la estructura ósea de los elementos posteriores de la quinta vértebra dorsal y del cuerpo de la sexta vértebra dorsal, inespecífica. Múltiples lesiones focales hepáticas hipovasculares, probablemente implantes secundarios. Cálculo en el lumen vesicular.

IMPRESIÓN:
Múltiples nódulos pulmonares bilaterales, compatibles con implantes secundarios. Adenopatías hiliar y axilar derechas. Lesiones focales hepáticas de aspecto secundario. Colelitiasis.